Informe de TC de tórax

Descripción de hallazgos:
Tráquea y bronquios permeables, de calibre conservado. En el lóbulo superior derecho persiste un pequeño nódulo de 5 mm sin cambios al comparar con estudio anterior. En el lóbulo inferior izquierdo también se observan dos pequeñas opacidades nodulares, también sin cambios. No se observan focos de condensación. Superficies pleurales normales. Grandes vasos de trayecto y calibre conservado. Arteria subclavia derecha aberrante como variante. Corazón de tamaño normal. Linfonodos hiliares y mediastínicos sin alteraciones. Suturas metálicas esternales. Cambios por cirugía de revascularización miocárdica.

Impresión diagnóstica:
Control de nódulo pulmonar derecho sin cambios al comparar con estudio previo.